Hallazgos: Árbol traqueo bronquial principal permeable. No se observa focos de condensación pulmonar. Bandas atelectásicas subsegmentarias en ambos lóbulos inferiores y en língula. Dos nódulos de 2mm en segmento apicoposterior del LSI y un nódulo de 2mm en segmento lingular, que ya se encontraban en examen previo. Disminución de tamaño de las adenopatías paratraqueales superiores e inferiores derechas, la mayor de ellas de aproximadamente 11x5mm - previamente medía 16x8 mm-. Leve disminución en el tamaño de las adenopatías en el hilio derecho, la mayor de ellas alcanzando mide 12x6mm - previamente 13x8 mm. Las estructuras vasculares mediastínicas no presentan alteraciones. Cámaras cardíacas de tamaño normal. No se observa derrame pleural.
Impresión diagnóstica: Control de Linfoma de Hodgkin con disminución de tamaño de adenopatias mediastinicas e hiliares derechas. Pequeños nódulos pulmonares, estables.